Descripción de hallazgos: Examen técnicamente adecuado, con buena opacificación de la arteria pulmonar y sus ramas. No se observa defectos de llene en el árbol arterial pulmonar compatibles con trombos. El tronco de la arteria pulmonar mide 26 mm de diámetro. Cámaras cardiacas de tamaño conservado, con relación VD/VI < 1. Ateromatosis aórtica y de vaso supraórticos. No se observa linfonodos mediastínicos aumentados de tamaño. Superficies pleurales y pericardio sin alteraciones. Árbol traqueo-bronquial principal permeable. Opacidades en vidrio esmerilado multifocales bilaterales de similar extensión, aunque de mayor densidad. Pequeños focos de condensación en los aspectos posteriores de los lóbulos superiores, que no estaban presentes en examen previo; los focos de condensación periféricos de los segmentos basales de los lóbulos inferiores han disminuido de tamaño. Esqueleto torácico sin lesiones de aspecto agresivo.
Impresión: Examen sin evidencia de tromboembolismo pulmonar. Similar extensión del compromiso pulmonar bilateral.